Hallazgos:
Se observan defectos de llene en las arterias pulmonares para el segmento anterior del lóbulo superior izquierdo compatibles con trombos. Tronco de la arteria pulmonar de 24 mm de diámetro. Cámaras cardiacas de tamaño conservado, con relación VD/VI < 1. Grandes vasos mediastínicos sin alteraciones. Derrame pericárdico. Placas ateromatosas aórticas calcificadas. Linfonodos mediastínicos paratraqueales inferiores derechos e izquierdos aumentados de tamaño de hasta 10mm. Condensación del lóbulo medio e inferior derecho y parte del superior. Múltiples nódulos pulmonares bilaterales. Moderado derrame pleura bilateral, loculado. Fracturas costales derechas de aspecto antiguo. Nódulo tiroídeo izquierdo de 16mm

Impresión:
Signos de tromboembolismo pulmonar en el segmento anterior del LSI. Moderado derrame pleura bilateral loculado. Condensación del lóbulo medio e inferior derecho y parte del superior. Múltiples nódulos pulmonares bilaterales. Nódulo tiroídeo izquierdo que se sugiere estudiar dirigidamente con ecografía. Linfonodos mediastínicos aumentados de tamaño de hasta 10mm. Ateromatosis aórtica.